Informe de TC de tórax

Hallazgos:
Examen técnicamente limitado por adquisición en espiración y artefacto de movimiento respiratorio. Árbol traqueo-bronquial principal permeable. Engrosamiento bilateral de las paredes bronquiales. En los segmentos basales del lóbulo inferior izquierdo se observa pequeños focos de condensación mal definidos, periféricos, con dilatación de algunos bronquiolos. Otro pequeño foco de relleno alveolar mal definido en el segmento basal posterior del lóbulo inferior derecho. Muy tenues densidades centrolobulillares en los lóbulos superiores, pudieran estar en relación con hábito tabáquico. Atelectasias subsegmentarias basales izquierdas y en el lóbulo medio. No se observa nódulos sospechosos. Quiste pulmonar de 15 mm de diámetro en el segmento basal posterior izquierdo. No se observa linfonodos mediastínicos aumentados de tamaño. Adenopatías axilares izquierdas de hasta 20 mm. Pleura y pericardio sin lesiones. Grandes vasos mediastínicos de trayecto y calibre normales. Placas ateromatosas calcificadas en la aorta. Corazón de tamaño normal. Aneurisma del septo interauricular de aproximadamente 12 mm. Nódulos tiroideos bilaterales, el mayor a derecha de 12 mm. Espondilosis cervical inferior dorsal multisegmentaria. Sin evidencia de lesiones óseas destructivas.

Impresión:
Pequeños focos de condensación periféricos en lóbulos inferiores, mayor a izquierda, de aspecto inflamatorio. Ateromatosis aórtica. Adenopatías axilares izquierdas, inespecíficas. Nódulos tiroideos.